Informe de TC de tórax

Descripción de hallazgos:
Adecuada opacificación de árbol arterial pulmonar y sus ramas. No se observan defectos de llene en la arteria pulmonar ni en sus ramas segmentarias, compatbiles con trombos. El tronco de la arteria pulmonar mide 25 mm. Corazón de tamaño aumentado, con relación VD/VI menor a uno. Grandes vasos mediastínicos de calibre y trayecto conservados. Catéter venoso yugular derecho con extremo distal en confluencia yúgulo-subclavia derecha. Adenopatías paratraqueales derechas, subaórticas, hiliares bilaterales y del ligamento pulmonar izquierdo. Árbol tráqueo-bronquial principal permeable con tubo traqueal que se encuentra a 46 mm de la carina. Foco de condensación y signos de disminución de volumen de los segmentos basales del LID, asociado a derrame pleural leve basal e intercisural y atelectasias subsegmentarias pasivas. Escaso derrame pleural izquierdo asociado a atelectasias pasivas basales y pequeña loculación adyacente a la aorta descendente de 28 x 15 mm. Fractura consolidada a nivel del cuerpo vertebral T7, estabilizada con tornillos interpedunculares y barras de fijación posterior. Fractura de arcos costales posteriores medios bilaterales. No se observan lesiones destructivas en el esqueleto torácico. Sonda enteral avanzada al estómago.

Impresión:
Examen sin evidencias de tromboembolismo pulmonar. Foco de condensación y atelectasia del LID. Derrame pleural bilateral mayor a derecha asociado a atelectasias pasivas, con loculación de parte del derrame izquierdo. Adenopatías mediastínicas.